TC de tórax
Descripción de hallazgos: Tráquea y bronquios principales permeables, valoración del parénquima pulmonar limitada por artefacto de movimiento respiratorio. Aorta torácica elongada, tortuosa con algunas calcificaciones. Esófago torácico con una sonda en su interior que se dirige hacia el abdomen. No observo derrame pericárdico. Arteria pulmonar de calibre normal, permeable. Derrame pleural bilateral severo sin realce de las hojas pleurales. Atelectasia de ambos lóbulos inferiores. Edema generalizado del tejido celular subcutáneo y adiposo mediastínico, no observo adenopatías. Catéter venoso central con extremo distal en aurícula derecha, presenta un defecto entorno a su trayecto en la vena cava superior, compatible con un trombo.
Impresión: Edema generalizado. Derrame pleural bilateral severo. Catéter venoso central con imagen sugerente de un trombo a nivel de la vena cava superior.